TC DE TÓRAX

HALLAZGOS:
Examen técnicamente adecuado, con buena opacificación de la arteria pulmonar y sus ramas. No se observan defectos de llene endovasculares en el árbol arterial pulmonar compatibles con trombos. Tronco de la arteria pulmonar de 40 mm de diámetro. Relación VD/VI < 1. ha aumentado respecto a ex. Previo. Ateromatosis cálcica aórtica. Adenopatías paraaórticas de hasta 18 mm. Corazón aumentado de tamaño. Árbol traqueo-bronquial principal permeable. Condensaciones atelectásicas en ambos lóbulos inferiores. Focos de condensación en el segmento anterior del LSD y en el lóbulo medio. Leve derrame pleural izquierdo. Severa escoliosis de la columna dorsal, de convexidad derecha, con marcada rotación de los cuerpos vertebrales y desplazamiento de estructuras mediastínicas y abdominales hacia la derecha. Elementos de fijación a nivel de la columna dorsal.

IMPRESIÓN:
Examen sin evidencias de tromboembolismo pulmonar. Dilatación del tronco de la arteria pulmonar, mayor que en estudio previo, compatible con hipertensión pulmonar. Condensaciones atelectásicas en ambos lóbulos inferiores. Focos de condensación en el LSD y en el lóbulo medio. Leve derrame pleural izquierdo. Cardiomegalia. Ateromatosis cálcica aórtica. Severa escoliosis de la columna dorsal.